Tomografía computada de tórax
Descripción de hallazgos: Arbol traqueobronquial principal permeable. En el parénquima pulmonar se observa un nódulo en vidrio esmerilado, de 9 mm en el segmento superior del lóbulo inferior derecho, y otro nódulo de similares características también en opacidad en vidrio esmerilado, de 3 mm en el segmento lateral del lóbulo medio. No observo nódulos sólidos. En el mediastino no se demuestra adenopatías, y los grandes vasos son de calibre y trayecto normal, corazón de tamaño normal. Timo de forma y tamaño conservado. No observo lesiones óseas.
Impresión: Dos nódulos pulmonares “en vidrio esmerilado”, podrían corresponder a fenómenos inflamatorios, se recomienda control evolutivo con tomografía computada no contrastada en 6 semanas.